Tomografía computada de tórax
Descripción de hallazgos: Árbol tráqueo bronquial principal permeable. No se observa imágenes de condensación ni nódulos sospechosos. Bandas atelectásicas subsegmentarias perihiliares derechas y en língula. Superficies pleurales y pericardio sin alteraciones. Cámaras cardíacas de tamaño normal. Calcificaciones en el anillo mitral y en arterias coronarias. No se observa derrame pericárdico. Leve dilatación del tronco de la arteria pulmonar, mide 31 mm. Restantes grandes vasos mediastínicos de calibre y trayecto normales. Vía venosa yugular izquierda con extremo distal en vena cava superior. No se observa linfonodos mediastínicos aumentados de tamaño. Aumento difuso del tamaño de la glándula tiroides . Pequeña hernia hiatal por deslizamiento. Alteración difusa de la densidad del esqueleto torácico, concordante con diagnóstico de referencia.
Impresión diagnóstica: Leve dilatación del tronco de la arteria pulmonar. Alteración difusa de la densidad del esqueleto torácico, compatible con diagnóstico de referencia. De línea Ateromatosis coronaria. Bocio difuso.